Informe de TC de tórax
Descripción de hallazgos: Árbol traqueo bronquial principal permeable. No se observan focos de condensación, contusos ni nódulos pulmonares mayores a 5 mm. Atelectasias subsegmentarias bibasales, mayores a izquierda, y del lóbulo medio. No se observa derrame pleural. Corazón de tamaño conservado. Mínima cantidad de líquido laminar pericárdico. Grandes vasos mediastínicos de calibre y trayecto conservados. No se observa linfonodos mediastínicos aumentados de tamaño. Artrodesis con tornillos transpediculares y barras posteriores desde T4 hasta porciones visibles de vértebras lumbares. No se observa fractura de los elementos de fijación. Injerto - sustituto óseo en relación a barras posteriores. Cage intersomático del T11-T12 hasta L1-L2. Ligero acuñamiento de T12- L1, sin cambios con respecto a estudios previos. Sin evidencias de lesiones traumáticas en esqueleto torácico.
Impresión: Mínimo derrame pericárdico. Atelectasias subsegmentarias bilaterales.